Tomografía computada de tórax
Hallazgos: Vía aérea principal permeable. Secreciones traqueales. No se observa imágenes de condensación ni nódulos mayores de 5 mm. Leve enfisema pulmonar de los lóbulos superiores. Grandes vasos mediastínicos de calibre conservado. No se observa placas ateromatosas calcificadas en la aorta ascendente, sí algunas hipodensas. Pequeñas placas cálcicas en aorta descendente, en el arco y en el origen de los vasos supraaórticos. No se observa observa derrame pleural. Corazón de tamaño normal. Extensa calcificación de vasos coronarios, mayor en el territorio izquierdo. Pericardio sin alteraciones. Distancia mínima del pericardio al VD es de 4 mm a nivel del apéndice xifoides. No se observa adenopatías mediastínicas. Esqueleto torácico sin lesiones de aspecto infiltrativo. Cálculos calcificados vesiculares de hasta 29 mm.
Impresión: Ateromatosis aortocoronaria y de vasos supraaórticos. Mínimo enfisema pulmonar. Colecistolitiasis.